Tomografía computada de tórax

Hallazgos:
Árbol traqueo-bronquial principal permeable. Cambios postquirúrgicos en el lóbulo inferior derecho (banda densa en relación a sutura metálica). Superficies pleurales y pericardio sin alteraciones. Corazón de tamaño normal. Grandes vasos mediastínicos de trayecto y calibre normales. No se observan linfonodos mediastínicos aumentados de tamaño. Esqueleto torácico sin lesiones traumáticas ni infiltrativas evidentes.

Impresión:
Cambios post quirúrgicos de metastatectomía del lóbulo inferior derecho.